Informe de TC de tórax

Descripción de hallazgos:
Examen técnicamente adecuado, con buena opacificación de la arteria pulmonar y sus ramas. No se observan defectos de llene en el árbol arterial pulmonar compatibles con trombos. Tronco de la arteria pulmonar de 25 mm de diámetro. Cámaras cardiacas de tamaño conservado, con relación VD/VI < 1. Grandes vasos mediastínicos sin alteraciones. No se observan linfonodos mediastínicos aumentados de tamaño. Superficies pleurales y pericardio sin alteraciones. Árbol traqueo-bronquial principal permeable. Foco de condensación de áreas en vidrio esmerilado de ubicación periférica en ambos lóbulos inferiores y focos de vidrio esmerilado panlobares de predominio periférico. Esqueleto torácico sin lesiones. Lesiones con densidad adiposa en cuerpos vertebrales T8 y T10. Incidentalmente se identifica esteatosis hepática.

Impresión:
Examen sin evidencias de tromboembolismo pulmonar. Hallazgos descritos son altamente sugerente de neumonía por covid-19. Esteatosis hepática. Lesiones hipodensas en cuerpos vertebrales T8 y T10 podrían corresponder a lipoma intraóseo.